INFORME DE TC DE TÓRAX

HALLAZGOS:
Diafragma ascendido. Pulmones disminuidos de volumen, con bandas atelectásicas en las bases secundarias al ascenso diafragmático. Densidades reticulares y en vidrio esmerilado, bilaterales, de predominio basal y periférico, asociadas a escasas bronquiectasias y bronquiolectasias por tracción. No se observa panal. Árbol tráqueo-bronquial principal permeable. Grandes vasos mediastínicos de trayecto y calibre normal. Pequeños nódulos pulmonares bilaterales menores de 3 mm de diametro, no calcificados. No se observa derrame pleural ni neumotórax. Linfonodos mediastínicos, no mayores de 10 mm en el eje menor. Corazón de tamaño normal. Calcificaciones en las paredes aórticas. Calcificaciones en arterias coronarias

IMPRESIÓN:
Signos de enfermedad pulmonar difusa con escasos elementos de fibrosis. Patrón no típico de UIP. Pequeños nodulos pulmonares de naturaleza indeterminada Ateromatosis aórtica y de arterias coronarias.